Tomografía computada de tórax
Hallazgos: Tráquea y bronquios principales de calibre normal, permeables. No se identifican nódulos pulmonares sospechosos ni imágenes de condensación. Bandas atelectásicas subsegmentarias en segmentos basales posteriores. Superficies pleurales y pericardio sin alteraciones Corazón de tamaño normal. Escasas calcificaciones en vasos coronarios. Grandes vasos mediastínicos de calibre normal. Aorta con placas de ateroma calcificadas en el cayado. No se observan linfonodos mediastínicos ni axilares aumentados de tamaño. Leve ascenso la unión esofagogástrica, con caracteres de hernia. En este estudio no contrastado se identifican algunas imágenes periesofágicas sugerentes de varices esofágicas. Esqueleto torácico sin lesiones de aspecto infiltrativo ni destructiva evidentes. En segmentos visualizados del abdomen se observan signos de daño hepático crónico y esplenomegalia. Calcificaciones en situación paravertebral derecha de los cuerpos T12 y L1.
Impresión: Examen sin evidencia de compromiso secundario del tórax. Bandas atelectásicas subsegmentarias en ambos lóbulos inferiores. Leve ateromatosis aórtica y de vasos coronarios. Pequeña hernia hiatal.